Hallazgos: Tráquea y bronquios permeables y de calibre normal. Nódulo de 4 mm. en el segmento apical del lóbulo superior derecho. Nódulo de 3 mm. en el segmento posterior del lóbulo inferior izquierdo. Mínimo derrame pleural izquierdo y leve condensación subpleural basal posterior asociada al derrame. Corazón de tamaño normal. Grandes vasos de calibre y configuración normal. El tronco de la arteria pulmonar principal mide 19 mm. Linfonodos hiliares y mediastínicos menores de 10 mm. Linfonodos axilares normales.
Impresión diagnóstica: Discreto derrame pleural izquierdo y leve condensación asociada al derrame. Pequeños nódulos pulmonares de naturaleza indeterminada.